DESCRIPCIÓN DE HALLAZGOS: Árbol tráqueo-bronquial principal permeable. Grandes vasos mediastínicos de trayecto y calibre normal. Placas calcificadas en las paredes aortics. Pulmones bien insuflados, sin sombras de condensación ni nódulos. Escasas imágenes de enfisema pulmonar. No se observa derrame pleural. No se observa linfonodos mediastínicos aumentados de tamaño. Corazón de tamaño normal. Hernia diafragmatica posterior izquierda, con contenido adiposo retroperitoneal. Placa pleural calcificada en el aspecto anterosuperior del hemitorax derecho.
IMPRESIÓN: Examen sin evidencias de diseminación intratoracica de su enfermedad de base.